Descripción de hallazgos:
Vía aérea principal permeable. Pulmones adecuadamente insuflados, sin imágenes de condensación. Engrosamiento septal liso difuso. Patrón micronodular aleatorio pulmonar bilateral. Atelectasia parcial del segmento basal posterior del lóbulo inferior izquierdo. Derrame pleural laminar a derecha y leve a izquierda. Corazón de tamaño normal. Aumento de grosor de la pared del VI. Pericardio sin alteraciones. Calcificaciones en el plano valvular aórtico. Grandes vasos mediastínicos de trayecto y calibre normales. Aorta con placas de ateroma calcificadas en su pared. Adenopatías mediastínicas con centro hipodenso, posiblemente necrótico a nivel infracarinal y paraesofágicas de hasta 11 mm y otras de menor tamaño en el hilio izquierdo y región cervical inferior izquierda. Lesión con captación periférica y centro hipodenso en el músculo subescapular derecho. Cambios postquirúrgicos posteriores de la vértebra D7 y de la vértebra D8. Leve enfisema epidural posterior y de las partes blandas paravertebrales en el sitio quirúrgico. Lesiones hipodensas en los cuerpos vertebrales T2 y T4, inespecíficas. Compromiso osteolítico escapular izquierdo. Fractura de aspecto compresiva del cuerpo vertebral D7, con masa de partes blandas paravertebral adyacente y leve compromiso del muro vertebral posterior. Pequeña hernia hiatal por deslizamiento. Varias lesiones esplénicas hipodensas, inespecíficas.

Impresión:
Patrón micronodular pulmonar bilateral que puede corresponde a una neoplasia con diseminación miliar o a una TBC. Adenopatías con centro hipodenso mediastínicas, cervicales izquierdas e hiliares izquierdas.. Lesión intramuscular subescapular derecha, que puede ser inflamatoria o neoplásica. Cambios postquirúrgicos de las vértebras D7 y D8, con fractura y componente de partes blandas de D7 y lesiones hipodensas en D2 y D4. Lesión osteolítica escapular izquierda, de aspecto secundario.